Hallazgos:
Tráquea y bronquios principales permeables. Vasos de mediastino de trayecto y calibre conservados. No se observa imágenes de condensación. Ya no es visible nódulo subpleural derecho descrito previamente. No se observa aparición de otros nódulos de aspecto sospechoso. Superficies pleurales sin alteraciones. Corazón de tamaño normal. No se observa derrame pericárdico. Linfonodos mediastínicos no mayores de 10 mm. Hemangioma en aspecto posterolateral izquierdo de cuerpo vertebral de T10, de 9,6 mm, sin cambios. Esqueleto torácico sin evidencias de lesiones infiltrativas. Pequeña hernia hiatal por deslizamiento.

Impresión:
Regresión del nódulo pulmonar del LID. Pequeña hernia hiatal.